Informe de TC de tórax
Hallazgos: Tráquea y bronquios principales permeables. Aumento de tamaño de los nódulos pulmonares conocidos. A modo de ejemplo los tres nódulos pulmonares de mayor tamaño miden 12 mm (previo 9 mm) en el segmento apical del lóbulo superior derecho (imagen 53), 9 mm (previo 6 mm) en el segmento apicoposterior del lóbulo superior izquierdo (imagen 44) y 15 mm (previo 13 mm) en el segmento basal posterior del lóbulo inferior derecho (imagen 237). Adicionalmente ha aparecido dos nódulos de 3 mm del segmento apical del lóbulo superior derecho (imagen 38 y 45). Quiste pulmonar aislado del segmento apicoposterior del lóbulo superior izquierdo sin cambios. No han aparecido focos de condensación. Superficies pleurales sin alteraciones. Corazón de tamaño normal. Pericardio fino. Tronco pulmonar de 23 mm de diámetro. Ya no es visible el defecto de llenado central en la rama de la arteria pulmonar hacia el segmento basal medial. Aorta torácica de calibre normal. Aumento de tamaño de las adenopatías de la cadena mamaria interna derecha, actualmente hasta 16 mm. Nódulo mamario retroareolar izquierdo de 6 mm, sin cambios. Catéter reservorio de quimioterapia infraclavicular derecho con extremo en vena cava superior. Esqueleto tóracico sin lesiones de aspecto agresivo.
Impresión: Progresión en número y tamaño de los nódulos pulmonares metastásicos, así como en tamaño de las adenopatías en cadena mamaria interna derecha. Resto del estudio sin cambios significativos que consignar.